Tomografía computada de tórax

Descripción de hallazgos:
Árbol traqueo-bronquial principal permeable. Pulmones adecuadamente insuflados, sin imágenes de condensación ni nódulos mayores a 5 mm. Superficies pleurales y pericardio sin alteraciones. Corazón de tamaño normal. Adecuada relación VD/VI<1 Aorta ascendente de calibre normal, mide 32 mm. No se observan imágenes evidentes de flap de disección, úlcera penetrante ni hematoma intramural. El cayado aórtico sin alteraciones y los vasos supra aórticos exhiben normal emergencia. Aorta torácica descendente de calibre normal, mide 24 mm. El tronco de la arteria pulmonar de calibre normal, mide 27 mm. No se observan linfonodos mediastínicos aumentados de tamaño. Esqueleto torácico sin lesiones traumáticas ni infiltrativas evidentes. El tronco celiaco presenta una dilatación focal a aproximadamente 9 mm del ostium, con una imagen sugerente de flap de disección, sin extensión ni compromiso en la vascularización de sus ramas principales.

Impresión:
Examen sin evidencias de un síndrome aórtico agudo. Flap de disección del tronco celiaco.